TC de tórax
Antecedentes clínicos: Metástasis pulmonares, derrame pleural. Se cuenta con estudio previo del 05/07/2020.
Hallazgos: Lesión masiforme mediastínica con realce heterogéneo y que mide 63 x 67 x 65 mm en sus diámetros transverso, anteroposterior y cefalocaudal respectivamente, que infiltra el miocardio ventricular izquierdo en su pared anterior medio ventricular así como surco interventricular. No se identifica extensión intracavitaria evidente en este estudio ni trombos. La masa descrita engloba el tercio proximal y medio de la DA, margina parte del tronco de la arteria pulmonar, engloba y estenosa su rama izquierda así como ramas arteriales lobares y segmentarias ipsilaterales. Estenosa e infiltra el bronquio fuente izquierdo y sus ramas segmentarias para el lóbulo superior. Además muestra extensa infiltración de la grasa epicárdica, pericardio y del tejido adiposo epipericárdico, observándose en continuidad con el marcado engrosamiento pleural irregular hacia el aspecto anterior de la cavidad pleural. También se aprecian múltiples implantes nodulares pleurales izquierdos de hasta 20 x 41 mm, los cuales determinan reacción perióstica, destrucción cortical y osteólisis en arcos costales anteriores primero al séptimo y en arcos posterolaterales 9º y 11º. Moderado a severo derrame pleural izquierdo, con densidad líquida y signos de loculación. Tráquea y bronquios fuente derecho permeables. Atelectasia casi completa del pulmón izquierdo. Campo pulmonar derecho, sin focos de condensación. Lesiones nodulares subpleurales en lóbulo superior derecho y lóbulo medio de hasta 6 mm. No se observa derrame pleural derecho. Aorta torácica de calibre normal. Adenopatías paratraqueales e hiliares bilaterales y subcarinales. Realce heterogéneo del bazo con algunas imágenes que pueden ser de origen nodular.
Impresión diagnóstica: Gran lesión mediastínica neoplásica, con compromiso infiltrativo del miocardio y pericardio y signos de extensión hacia la cavidad pleural izquierda. Extenso engrosamiento e implantes nodulares pleurales, con signos de osteólisis de arcos costales según lo descrito. Moderado derrame pleural izquierdo loculado. Nódulos subpleurales en pulmón derecho de naturaleza indeterminada.